INFORME DE TC DE TÓRAX
HALLAZGOS: Artefacto de movimiento, lo que limita la calidad de la imagen. Derrame pleural que ocupa todo el hemitórax izquierdo con atelectasia pulmonar completa ipsilateral. Lóbulo pulmonar derecho bien expandido y de adecuada transparencia. Tráquea y bronco principal derecho de calibre conservado. El lumen del bronquio fuente izquierdo se observa parcialmente ocupado por secreciones. Aorta y vasos supra-aórticos de calibre conservado. Arteria pulmonar de hasta 31 mm de diámetro. Linfonodos supradiafragmaticos, paraaorticos y prevascuares. El mayor de ellos de 11 mm En los cortes abdominales altos se observa líquido libre intraabdominal.
IMPRESIÓN: Derrame pleural masivo izquierdo asociado a atelectasia pulmonar ipsilateral. Adenopatías mediastínicas.